TC de tórax
Descripción de hallazgos: Adecuado opacificación del tronco de la arteria pulmonar, que es de calibre normal (20 mm) No se observan defectos de llenado de las ramas de la arteria pulmonar, tanto principales como segmentarias y subsegmentarias. Corazón de tamaño normal con relación VD/VI menor de 1 Grandes vasos mediastínicos permeables y de calibre conservado. Placas ateromatosas calcificadas parietales aórticas y en arterias coronarias. No se observan adenopatías mediastínicas. Hernia hiatal por deslizamiento del fondo gástrico al tórax. Tráquea y vía aérea principal permeable, de calibre normal. Extenso enfisema centrolobulillar y paraseptal difuso. Nódulo de bordes lobulados de 13 mm en el segmento medial del lóbulo medio. Opacidad nodular con broncograma aéreo de 10 mm en el segmento lateral del lóbulo medio. Nódulo de bordes irregulares de 18 mm, con bordes espiculados, adosado a la cisura mayor en el segmento lingular superior. Foco de ocupación de espacio aéreo periférico en el LID. Fractura por aplastamiento del cuerpo vertebral de D6
Impresión diagnóstica: · Sin evidencias de tromboembolismo pulmonar. · Nódulos pulmonares de aspecto neoplásico bilaterales. · Enfisema pulmonar severo. · Hernia hiatal. · Aterosclerosis aórtica y coronaria. · Fractura del cuerpo vertebral de D6